Informe de TC de tórax
Hallazgos: Traquea y bronquios principales de calibre conservado y permeables. Corazón de tamaño normal No se observa derrame pericardico Aorta y tronco de arteria pulmonar de calibre normal. Parénquima pulmonar de adecuada transparencia. Opacidad en vidrio esmerilado difuso en el lobulo inferior izquierdo Atelectasia lineal basal izquierda No se observa derrame pleural ni neumotorax. Barras posteriores de estabilización con tornillos interpedunculares en L1 y L4. Rasgo de fractura consolidada en el arco posterior de la 8° costilla izquierda
Impresión: Opacidad en vidrio esmerilado difuso de predominio en el lobulo inferior izquierdo que pudiera corresponder a focos de hemorragia alveolar. Atelectasia pasiva lineal basal izquierda Fractura costal izquierda